TC de tórax
Descripción de hallazgos: Árbol traqueo-bronquial principal permeable. Pulmones adecuadamente insuflados, sin imágenes de condensación. Pequeños nodulos solidos con caracteristicas de linfonodos intrapulmonares en el lobulo inferior derecho y lobulo medio, sin cambios. Opacidad para cisural izquierda, plana de 10 mm (Imagen 55); sin variaciones. Corazón de tamaño normal. Pericardio sin alteraciones. Grandes vasos mediastínicos de trayecto y calibre normales. Pequeños linfonodos para cardíacos de hasta 4 mm. No se observan linfonodos mediastínicos aumentados de tamaño. Tejido tímico en mediastino anterior y bocio difuso, sin cambios significativos. Esqueleto torácico sin lesiones traumáticas ni destructivas.
Impresión: Nódulos pulmonares de aspecto benigno, sin cambios significativos. Bocio tiroideo difuso, sin cambios significativos.